Informe de TC de tórax
Hallazgos: Examen técnicamente limitado pro artefacto de movimiento. No se observan defectos de llene evidente en el árbol arterial pulmonar compatibles con trombos. Tronco de la arteria pulmonar de 28 mm de diámetro. Cámaras cardiacas de tamaño conservado, con relación VD/VI < 1. Hipertrofia ventricular izquierda Grandes vasos mediastínicos sin alteraciones. Adenopatía paratraqueal superiro izquierda de 17 mm. Linfonodo paracardíaco izquierdo de 9 m. No se observan otras linfonodos mediastínicos aumentados de tamaño. No se observa derrame pleural derecho ni derrame pericárdico. Árbol traqueo-bronquial principal permeable. Pulmón derecho adecuadamente insuflados, sin imágenes de condensación ni nódulos. Severo derrame pleural izquierdo, asociado a atelectasia parcial de los lóbulos superior e inferior izquierdo. No identifico nódulos pleurales. Catéter venoso yugular derecho con extremo distal en aurícula derecha. Esqueleto torácico sin lesiones evidentes.
Impresión: Examen sin evidencias de tromboembolismo pulmonar. Severo derrame pleural izquierdo, asociado a atelectasia parcial de los lóbulos superior e inferior izquierdo. Adenopatía paratraqueal superior izquierda.